HALLAZGOS: Árbol tráqueo-bronquial principal permeable. No se identifica imágenes de condensación. Enfisema pulmonar extenso, de predominio centrolobulillar bilateral. Cambios cicatriciales pleuropulmonares apicales izquierdos, con un nódulo parcialmente calcificado periférico de 11 mm, sin cambios. Nódulos sólidos bilaterales, sin variaciones significativas: - De 4 y 6 mm en el segmento apicoposterior del LSI (imagen 46 y 92 respectivamente). - De 4 mm en el segmento anterior del lóbulo superior derecho (imagen 90). Pequeños nódulos pulmonares bilaterales menores a 3 mm. No se observa derrame pleural. Grandes vasos mediastínicos de trayecto y calibre normal. Placas ateromatosas parcialmente calcificadas en troncos supraaórticos, arco aórtico y aorta descendente. Corazón de tamaño normal. Pericardio sin alteraciones. Calcificaciones coronarias. Linfonodos mediastínicos de hasta 10 mm, sin cambios significativos. Reservorio de quimioterapia pectoral derecho, con extremo distal en aurícula derecha. Pequeña lesión esclerótica bien definida, de aspecto no agresivo de 5 mm en el sexto arco costal posterior derecho y en el cuerpo vertebral de T10 de 7mm, pueden corresponder a focos de enostosis. Cambios degenerativos de la columna dorsal. Nódulo hipodenso tiroideo derecho de 11 mm.
IMPRESIÓN DIAGNÓSTICA: Nódulos pulmonares bilaterales, sin cambios. Enfisema pulmonar bilateral. Ateromatosis aortocoronaria y de troncos supraaórticos.